Tomografía computada de tórax

Hallazgos:
Árbol tráqueo-bronquial principal permeable. Extenso derrame pleural derecho, en relación al cual hay disminución de volumen pulmonar derecho, y atelectasia de lóbulo medio y lóbulo inferior. Condensación periférica del LII y opacidades mal definidas en vidrio esmerilado en segmentos anterior y lingular del LSI. Banda parenquimatosa retráctil del LSD. Grandes vasos mediastínicos de trayecto normal. Leve aumento de calibre del tronco de arteria pulmonar, mide 30 mm. Placas ateromatosas calcificadas en cayado aórtico y arterias coronarias. Linfonodos mediastínicos, el de mayor tamaño de 10 mm de ubicación pretraqueal y en ventana aortopulmonar. Corazón de tamaño normal.

Impresión:
Extenso derrame pleural derecho, de caracterización limitada en estudio no contrastado. Condensación periférica del LII que plantea infarto pulmonar versus neumonía organizada. Adenopatías mediastínicas.